DESCRIPCIÓN DE HALLAZGOS:
Vía aérea principal permeable. No se observa focos de condensación ni nódulos sospechosos. Opacidades basales izquierdas, sin cambios. No se observan engrosamiento ni derrame pleural. Corazón de tamaño normal. Grandes vasos del mediastino sin alteraciones. Las adenopatías mediastínicas e hiliares no presentan cambios significativos respecto a estudio previo. No se observa lesión ósea destructiva en el esqueleto torácico.

IMPRESIÓN:
Adenopatías hiliares y mediastínicas sin cambios significativos.